ANTECEDENTES:
Seguimiento de nódulo pulmonar. No se cuenta con exámenes previos para comparar.

HALLAZGOS:
Tráquea y bronquios permeables. Leve dilatación bronquial cilíndrica izquierda. Engrosamiento bronquial bilateral mayor de los lóbulos inferiores. Ascenso del hemidiafragma derecho. Enfisema pulmonar centrolobulillar y paraseptal mayor en la regiones superiores. En el lóbulo superior derecho se observa una cicatriz retráctil, asociado a calcificaciones y dilatación bronquial. Nódulo de esta lesión nodular, mide 24 mm de diámetro y contornos bien delimitados. Bandas parenquimatosas adyacentes, de aspecto cicatricial. En el lóbulo superior izquierdo se observa una opacidad cicatricial, cuyos contornos se observan mal definidos. En el espesor de él hay nódulo de 7,4 mm con una gruesa calcificación. Bandas parenquimatosas de aspecto atelectásico- cicatricial basal bilateral. No se observa derrame pleural. Placas de ateroma calcificadas en la pared aórtica y en arterias coronarias. Tronco de la arteria pulmonar mide 32 mm. Corazón de tamaño normal. No se observan linfonodos hiliares o mediastínicos aumentados de tamaño. Glándula tiroides aumentada de volumen y de estructura levemente heterogénea. Colelitiasis como hallazgo incidental.

IMPRESIÓN:
Enfisema pulmonar. Cicatrices parenquimatosas bilaterales en lóbulos superiores. A derecha se asocia a una lesión nodular, que puede ser parte de la cicatriz, pero no es posible descartar una lesión de otra naturaleza. Se sugiere comparar con exámenes previos. Granuloma parcialmente calcificado en el lóbulo superior izquierdo. Cambios inflamatorios bronquiales y bronquiectasias cilíndricas leves en el LII. Bocio.